Informe de TC de tórax
Descripción de hallazgos: Tórax con aumento del diámetro anteroposterior. Árbol traqueo-bronquial principal permeable. Pulmones sin imágenes de condensación. Pequeños nódulos pulmonares bilaterales, uno de ellos sólido de mayor tamaño que en examen previo, aumento de 2 a 4 mm, ubicado subpleural en el segmento superior del lóbulo inferior izquierdo (imagen 136); los restantes pequeños nódulos pulmonares bilaterales no muestran cambios. No han aparecido nuevos nódulos. Leve enfisema paraseptal. Superficies pleurales y pericardio sin alteraciones. Corazón de tamaño normal. Nódulo calcificado de 7mm en tejido adiposo epicárdico, sin cambios. Grandes vasos mediastínicos de trayecto y calibre habituales. Placas calcificadas en la pared aórtica y arterias coronarias. No se observa linfonodos mediastínicos aumentados de tamaño. Esqueleto torácico sin lesiones infiltrativas evidentes.
Impresión: Pequeños nódulos pulmonares, uno de ellos en el lóbulo inferior izquierdo de mayor tamaño. Aterosclerosis aorto-coronaria. Leve enfisema pulmonar.